Informe de TC de tórax
Hallazgos: Árbol traqueo- bronquial adicional permeable. Diminuta bulla subpleural, de aproximadamente 3 mm en el vértice derecho. Foco de relleno alveolar parcial en segmento posterior del lóbulo superior derecho y tenue vidrio esmerilado en segmento apical del lóbulo inferior derecho. Atelectasias lineales subsegmentarias en el lóbulo inferior derecho. No se observan nódulos sospechosos. Leve neumotórax derecho. Tubo de pleurostomía con extremo distal en segmento apical del lóbulo superior derecho. Derrame pleural derecho laminar. Corazón de tamaño normal. No se observa derrame pericárdico. Grandes vasos mediastínicos de trayecto y calibre normales. No se observa linfonodos mediastínicos aumentados de tamaño. Esqueleto torácico sin lesiones traumáticas destructivas.
Impresión: Foco de relleno alveolar y vidrio esmerilado derecho, sugerente de edema por reexpansión. Leve neumotórax derecho, diminuta bulla subpleural apical derecha.